DESCRIPCIÓN DE HALLAZGOS:
Árbol tráqueo-bronquial principal permeable. Leve derrame pleural bilateral simétrico. Condensación en ambos lóbulos inferiores y disminución de volumen mayor a derecha. Grandes vasos mediastínicos de trayecto y calibre normal. No se observan linfonodos mediastínicos aumentados de tamaño. Corazón de tamaño normal. Vía venosa insinuada en vena cava superior.